TC de tórax

Hallazgos:
Aorta torácica de calibre y trayecto normal en todos sus segmentos. Presenta calibres máximos de 23 x 19 mm en el anillo aórtico, 26 mm en la porción sinusal, 22 mm en unión sino tubular, 24 mm en aorta ascendente y 20 mm en aorta descendente torácica. Placas hipodensas con escasas calcificaciones en arco aórtico y aorta ascendente. Arterias subclavias de calibre y trayecto normales. Grandes vasos mediastínicos de calibre y trayecto normales. Corazón de tamaño normal. No se identifican trombos intracavitarios. Pericardio sin alteraciones. No se observa derrame pleural. Árbol traqueo-bronquial principal permeable. No se observan imágenes de condensación. Opacidad nodular irregular de 7 mm con cavitación central, en segmento apical del lóbulo superior derecho (imagen 65). Nódulo subsólido de 5mm en segmento superior del lóbulo inferior izquierdo (imagen 139) y pequeño nódulo sólido de 2 mm en lóbulo superior derecho (imagen 112). Imagen cistoídea basal derecha y escaso retículo bibasal, inespecíficas. Finas atelectasia bibasales y en lóbulo medio. No se observan adenopatías mediastínicas ni axilares. Signos de mastectomía derecha, con una pequeña calcificación en región pectoral derecha..

Impresión:
Examen sin evidencia de aneurisma de la aorta torácica. Ateromatosis aórtica. Opacidad nodular irregular del lóbulo superior derecho, de naturaleza indeterminada. Se sugiere control tomográfico estricto en al menos 3 meses.